Informe de TC de tórax

Hallazgos:
Árbol traqueo-bronquial principal permeable con presencia de secreciones en el lumen del bronquio principal derecho. Bulas apicales derechas de hasta 6 cm asociado a enfisema centroacinar y paraseptal bilateral de predominio en ambos lóbulos superiores. Áreas de vidrio esmerilado con leve engrosamiento septal, simétricas, de predominio en zonas declives bilaterales, mayor en ambas bases que pudiese corresponder a áreas de contusión pulmonar. No se observan imágenes de condensación. Superficies pleurales y pericardio sin alteraciones. Corazón de tamaño normal. Grandes vasos mediastínicos de trayecto y calibre normales. No se observan linfonodos mediastínicos aumentados de tamaño. Fractura no desplazada de los arcos costales anteriores de las 2da, 3era y 4ta costillas derechas y de los arcos posteriores de las 7ma y 8va costillas derechas, éstas últimas levemente desplazadas.

Impresión:
Imagen de vidrio esmerilado y leve engrosamiento septal en zonas de declive bilateral, que pudiesen corresponder áreas de contusión pulmonar. Fracturas costales derechas según lo descrito. Enfisema paraseptal y centrolobulillar bilateral. Bulas apicales derechas.